Hallazgos: Aorta torácica de calibre y trayecto conservados en todos sus segmentos. No se observa engrosamientos parietales, hematoma intramural ni flap de disección. Orígenes de los troncos supraaórticos, tronco celíaco, arteria mesentérica superior, arterias renales y arteria mesentérica inferior permeables y de calibre conservado. Leve ateromatosis aórtica. Tronco de la arteria pulmonar de 21 mm de diámetro. No se observa trombos en sus ramas principales. Corazón de tamaño normal. Imagen hipodensa subendocardica en la pared septal del tercio medio - inferior del VI, que puede ser de origen secuelar isquémico. Calcificaciones coronarias. Linfonodos mediastínicos de tamaño normal. No se observa derrame pleural ni pericárdico. Árbol traqueo-bronquial principal permeable. Opacidades reticulares periféricas bilaterales en los de los segmentos basales, que impresionan estar en contexto de hipoinsuflación. Banda parenquimatosa de aspecto residual en el segmento superior del lóbulo inferior izquierdo. No se observa imágenes de condensación ni nódulos mayores a 5 mm Esqueleto torácico sin lesiones traumáticas ni infiltrativas.
Impresión diagnóstica: Leve ateromatosis aortocoronaria.